Informe de TC de tórax

Hallazgos:
Aorta torácica de calibre y trayecto conservados en todos sus segmentos. La región sinusal mide 29 x 31 x 29 mm, la unión sinotubular mide 29 x 30 mm, la aorta ascendente 26 x 24 mm, el arco transversa 22 mm, istmo 20 x 23 mm y la aorta descendente de 18 mm. No se observa colaterales sistémicas ni dilatación de arterias mamarias. Orígenes de los troncos supraaórticos, tronco celíaco, arteria mesentérica superior y arterias renales permeables y de calibre normal. El origen de las arterias coronarias es normal. Tronco de la arteria pulmonar de calibre normal, mide 23 mm. Corazón de tamaño normal. Sin derrame pericárdico. No se observa linfonodos mediastínicos mayores de 10 mm. Superficies pleurales y pericardio sin alteraciones. Tráquea y bronquios fuentes permeables, de calibre normal. No se observan focos de condensación, ni nódulos, derrame pleural ni neumotórax. Esqueleto torácico sin lesiones.

Impresión diagnóstica:
Estudio sin hallazgos patológicos.